Tomografía computada de tórax

Hallazgos:
Árbol traqueo-bronquial principal permeable. No se observan imágenes de condensación ni nódulos sospechosos. Superficies pleurales y pericardio sin alteraciones. Corazón de tamaño normal. Grandes vasos mediastínicos de trayecto y calibre normales. No se observan linfonodos mediastínicos aumentados de tamaño. No se observan lesiones óseas traumáticas ni destructivas.

Impresión:
Examen sin hallazgos patológicos.